Informe de TC de tórax
Antecedentes: Fibrosis pulmonar Hallazgos Árbol traqueobronquial principal permeable Engrosamientos pleuropulmonares en ambos lóbulos superiores con bronquiectasias y bronquiolectasias por tracción. Áreas de atenuación en vidrio esmerilado y retículo intralobulillar de distribución central, peribroncovascular y periférica en la mitad inferior de ambos pulmones, asociadas también a bronquiolectasias y bronquiectasias por tracción, con mayor expresión de estas últimas en los lóbulos inferiores, los cuales presentan marcada disminución de volumen. Escaso panal en las bases. Leve neumomediastino Corazon de tamaño en rango normal. Calcificaciones en arterias coronarias. Tronco de la arteria pulmonar dilatado ( 34 mm) Ateromatosis en arteria aorta ascendente, cayado aórtico, aorta descendente, troncos supra aórticos y porciones visibles aorta abdominal Linfonodos mediastínicos discretamente aumentados de tamaño Espondilosis dorsolumbar multisegmentaria. No se observan lesiones óseas traumáticas ni destructivas Nódulo tiroideo izquierdo de 8 x 8 mm
Impresión diagnóstica: Signos sugerentes de fibroelastosis pleuropulmonar en lóbulos superiores, asociada a extensa enfermedad pulmonar fibrosante de predominio basal, tipo NSIP (bronquiectasias centrales y periféricas, escaso panal). Dilatación de la arteria pulmonar lo que puede traducir hipertensión pulmonar. Leve neumomediastino